DESCRIPCIÓN DE HALLAZGOS: Árbol traqueo-bronquial principal permeable. Bronquiectasias cilíndricas segmentarias y subsegmentarias en el lóbulo inferior izquierdo. Elevación del hemidiafragma izquierdo. En segmento basal lateral de lóbulo inferior derecho se observan varias imágenes nodulares de relleno alveolar peribroncovasculares y subpleurales, confluentes, rodeadas por halo de vidrio esmerilado. En segmento anterior de lóbulo superior izquierdo se observa pequeña imagen calcificada de 4 mm, benigna. Banda atelectásica basal izquierda. Leve derrame pleural izquierdo. A derecha sin derrame. Corazón de tamaño aumentado. Leve cantidad de derrame pericárdico. Tronco de arteria pulmonar aumentado de calibre, mide 32 mm de diámetro. Placas de ateroma calcificadas en aorta y coronaria derecha. No se observa linfonodos mediastínicos aumentados de tamaño. Signos de patología degenerativa vertebral multisegmentaria. No se observa lesiones óseas destructivas.
IMPRESIÓN: Focos de relleno alveolar en el lóbulo inferior derecho, que podrían estar en contexto de infección. Se sugiere controlar. Leve derrame pleural izquierdo. Cardiomegalia. Leve derrame pericárdico. Tronco pulmonar levemente aumentado de diámetro. Ateromatosis aórtica y coronaria derecha. Bronquiectasias del lóbulo inferior izquierdo.